Tomografía computada de tórax
Hallazgos: Tráquea y bronquios permeables y de calibre normal. En el segmento posterior del lóbulo superior izquierdo se observa cambios cicatriciales caracterizados por opacidades lineales gruesas, disminución de volumen, dilatación bronquial y calcificaciones. También se observa leves cambios cicatriciales en el segmento ápico posterior del lóbulo superior izquierdo, de similares características. No se observa focos de condensación. En el segmento anterior del lóbulo superior izquierdo se observa un foco de aumento de densidad en vidrio esmerilado pseudonodular, inespecífico que puede corresponder a un foco inflamatorio. En el segmento posterior del lóbulo inferior izquierdo se observa un nódulo que mide 6 mm. Nódulo de 4 mm en el segmento superior del lóbulo inferior derecho. Nódulo en la língula de 3 mm. Superficies pleurales normales. Grandes vasos de calibre normal, de trayecto tortuoso y con calcificaciones parietales. Corazón aumentado de tamaño. No se observa linfonodos hiliares o mediastínicos aumentados de tamaño. No se observa adenopatías en las regiones cervicales inferiores visibles ni en las axilas.
Impresión: Cambios cicatriciales en lóbulos superiores, más probablemente secundario a tuberculosis. Foco de aumento de densidad en vidrio esmerilado, que puede corresponder a un foco inflamatorio-infeccioso. Pequeños nódulos pulmonares de aspecto tomográfico indeterminado. Se sugiere controlar. Corazón aumentado de tamaño.